Tomografía computada de tórax
Hallazgos: Árbol traqueo-bronquial principal permeable. Atelectasia parcial de los segmentos apical y posterior del LSD, con leves bronquiectasias y calcificaciones de hasta 5 mm a este nivel. Nódulo pulmonar de 8 mm, calcificado, en el segmento superior del LID, de aspecto benigno. Nódulo de 4 mm en este mismo segmento y nódulo pulmonar de 5 mm en la periferia de la língula, de naturaleza indeterminada. Superficies pleurales y pericardio sin alteraciones. Dilatación del ventrículo izquierdo, con calcificaciones a nivel del septum, pared anterior y ápice, en contexto de secuelas de infarto antiguo. Ateromatosis cálcica de las arterias coronarias y de la aorta abdominal. No se observan linfonodos mediastínicos aumentados de tamaño. Tiroides heterogénea, con una calcificación de 9 mm inespecífica. Esqueleto torácico sin lesiones.
Impresión: Dilatación del ventrículo izquierdo, con calcificaciones a nivel del septum, pared anterior y ápice, en contexto de secuelas de infarto antiguo. Atelectasia de aspecto cicatricial en el LSD. Nódulo pulmonar de naturaleza indeterminada en la periferia de la língula y LSD. Nódulo pulmonar de aspecto benigno en el segmento superior del LID, Ateromatosis cálcica de las arterias coronarias y de la aorta abdominal.